DESCRIPCIÓN DE HALLAZGOS: Pulmones adecuadamente insuflados. Grandes vasos mediastínicos de trayecto y calibre normal. Pulmones adecuadamente insuflados, sin imágenes de condensación ni nódulos mayores a 3 mm. No se observa linfonodos mediastínicos aumentados de tamaño. Adenopatía paracardiaca derecha de 10 mm. No se observa derrame pleural ni neumotórax. Corazón de tamaño normal. No se observa derrame pericárdico.
IMPRESIÓN: Adenopatía paracardiaca derecha. Resto del examen sin hallazgos de significado patológico.